Informe de TC de tórax
Hallazgos: Árbol traqueo-bronquial principal permeable. Se identifican pequeñas áreas de vidrios esmerilado de aproximadamente en la región subpleural del segmento superior del LID y en el segmento ápico-posterior del LSI, sugerentes de focos de contusión. No se identifican nódulos sospechosos. Superficies pleurales y pericardio sin alteraciones. Corazón de tamaño normal. Grandes vasos mediastínicos de trayecto y calibre normales. No se observan linfonodos mediastínicos aumentados de tamaño. Se identifica fractura conminuta de rasgo principal oblicuo de la unión del tercio medio con el tercio distal de la clavícula izquierda, la que se encuentra cabalgada y con desplazamiento anterior de su fragmento proximal Resto del esqueleto torácico sin lesiones traumáticas evidentes.
Impresión: Imágenes en vidrio esmerilado en el parénquima pulmonar sugerente de focos de contusión. Fractura de la unión del tercio medio y distal de la clavícula izquierda.